Tomografía computada de tórax

Descripción de hallazgos:
Vía aérea principal permeable. No se identifican focos de condensación ni nódulos sospechosos. Atelectasia parcial del lóbulo inferior izquierdo que compromete los segmentos basales y segmentaria del segmento posterobasal del lóbulo inferior derecho. Derrame pleural bilateral moderado a izquierda con componente intracisural y leve a derecha. Corazón de tamaño normal, no se observa derrame pericárdico. Grandes vasos mediastínicos de trayecto y calibre normal. No se identifican adenopatías mediastínicas ni hiliares. Secuela de fractura antigua del tercio medio de la clavícula izquierda. No se identifican lesiones óseas destructivas en el esqueleto torácico.. Catéter venoso subclavio izquierdo con extremo distal insinuado en atrio derecho.

Impresión:
Derrame pleural bilateral mayor a izquierda. Atelectasia parcial del lóbulo inferior izquierdo y segmentarias del lóbulo inferior derecho